INFORME DE TC DE TÓRAX
HALLAZGOS: Se logra adecuada opacificación de arteria pulmonar y sus ramas principales. Calibre de tronco de arteria pulmonar en el limite normal superior. No se observan imágenes sugerentes de trombos intraluminales. Relación ventrículo derecho / ventrículo izquierdo menor a uno Árbol traqueobronquial principal permeable. Vasos mediastínicos de calibre y trayecto conservado. Nódulo de 6 mm en el segmento basal anterior del lóbulo inferior derecho. Nódulo de 6 mm en el segmento basal anteromedial del lóbulo inferior izquierdo. Nodulo de 3 mm en el segmento anterior del lobulo superior izquierdo. No se observan signos de condensación ni neumotórax. No se observa derrame pleural. Corazón de tamaño normal. Calcificaciones parietales aórticas. No se identifican linfonodos mediastínicos aumentados de tamaño.
IMPRESIÓN: Examen negativo para tromboembolismo pulmonar. Nodulos pulmonares de naturaleza indeterminada